Informe de TC de tórax
Hallazgos: Árbol traqueo bronquial principal permeable. No se encontró áreas de condensación, masas ni signos de compromiso intersticial en el parénquima pulmonar. Opacidades lineales en los segmentos basales de los lóbulos inferiores, compatibles con atelectasias subsegmentarias. En el mediastino no se encontró adenopatías, la aorta y la arteria pulmonar son de calibre normal. Corazón de tamaño normal, signos sugerentes de hipertrofia concéntrica del ventrículo izquierdo. No observo derrame pleural. Mínimo derrame pericárdico de distribución anterior. No se observa adenopatías mediastínicas ni hiliares.
Impresión diagnóstica: Estudio sin evidencia de adenopatias. Hallazgos sospechosos de hipertrofia concéntrica del ventrículo izquierdo, se sugiere estudio dirigido.